Hallazgos:
Árbol traqueo-bronquial principal permeable. No se observa focos de condensación ni nódulos pulmonares de carácter sospechoso. Patrón reticular subpleural asociado a bronquiectasias y bronquiolectasias por tracción y vidrio esmerilado, con gradiente ápico basal, sin variaciones significativas en cuanto a la extensión, sin embargo, han aparecido pequeñas imágenes quísticas en el ángulo costofrénico derecho del pulmón, como panalización inicial. Material de sutura en el pulmón derecho. Superficies pleurales y pericárdica sin alteraciones. Corazón de tamaño normal. Grandes vasos mediastínicos de calibre y trayecto normales. Adenopatías mediastínicas sin variaciones. Esqueleto torácico sin lesiones traumáticas ni infiltrativas evidentes, con cambios degenerativos. Nódulo sólido mamario derecho de 19 mm, que en examen previo medía 16 mm.

Impresión diagnóstica:
Enfermedad pulmonar difusa fibrosa, estable en extensión pero con mínima progresión basal derecha. Aumento de tamaño del nódulo sólido mamario derecho. Adenopatías mediastínicas, estables.